Descripción de hallazgos: Traquea, vía aérea central permeables, de calibre en límites normales, sin evidenciarse bronquiectasias. Pulmones bien expandidos, de arquitectura y volumen normales, en el lóbulo superior izquierdo persiste un nódulo en vidrio esmerilado puro de 5 mm (imagen 37). No se reconocen nuevos nódulos pulmonares sospechosos. Superficies pleurales normales. Tiroides aumentada de tamaño, de aspecto nodular.
Impresión: Control de nódulo pulmonar en vidrio esmerilado, el cual ha permanecido estable. Bocio nodular, se sugiere caracterizar con ultrasonido.